INFORME DE TC DE TÓRAX

HALLAZGOS:
Árbol traqueo-bronquial principal permeable. Atelectasias subsegmentarias en los segmentos posteriores de ambos pulmones, de predominio en lóbulos inferiores. No se identifica imágenes de condensación ni nódulos. Derrame pleural laminar izquierdo. Corazón de tamaño normal. Grandes vasos mediastínicos de trayecto y calibre normales. No se observan linfonodos mediastínicos aumentados de tamaño. Esqueleto torácico sin lesiones traumáticas ni infiltrativas evidentes.

IMPRESIÓN:
Atelectasias subsegmentarias bilaterales, de predominio en lóbulos inferiores. Mínimo derrame pleural izquierdo.